HALLAZGOS: Aorta torácica de calibre y trayecto conservados en todos sus segmentos. Válvula aórtica de morfología tricuspídea. Extenso flap de disección toraco-abdominal, que se inicia distal al origen de la arteria subclavia izquierda en la aorta descendente. Vasos supraaórticos de calibre conservado, sin signos de disección. Arterias bronquiales de calibre normal. Tronco de la arteria pulmonar de 26 mm de diámetro. Corazón de tamaño normal. Linfonodos mediastínicos de tamaño conservado. Superficies pleurales y pericardio sin alteraciones. Árbol traqueo-bronquial principal permeable. No se observa imágenes de condensación ni nódulos. Esqueleto torácico sin lesiones.
IMPRESIÓN: Disección aórtica tóraco-abdominal Standford B.